DESCRIPCIÓN DE HALLAZGOS: Vía aérea principal permeable. No se observan focos de condensación. Nódulo pulmonar sólido de 4 mm en el segmento basal lateral del LII, sin cambios. Tampoco ha variado de tamaño en nodulo poligonal del LM, mide 6 mm. No se observa derrame pleural ni neumotórax. No se observa linfonodos mediastínicos aumentados de tamaño. Grandes vasos mediastínicos de trayecto y calibre normal. Calcificaciones coronarias. Corazón de tamaño normal, sin derrame pericárdico.
IMPRESIÓN: Nódulos pulmonares sólidos en LM y LII de aspecto indeterminado, sin cambios respecto a examen anterior. Ateromatosis coronaria.